Hallazgos:
Árbol traqueo-bronquial principal permeable. Los nódulos pulmonares visualizados en estudio previo no presenta cambios de morfología ni tamaño, mide hasta 5 mm. No han aparecido otros nódulos. El nódulo de mayor tamaño subpleural de 5 mm en el segmento basal lateral del LII (imagen 198). No se observan imágenes de condensación. Superficies pleurales sin engrosamientos o derrame. No se observa neumotórax. Aorta torácica de trayecto y calibre conservado. Placas de calcio en la pared aórtica y en arterias coronarias. El tronco de la arteria pulmonar de calibre normal, mide 23 mm. Corazón de tamaño normal. Pericardio sin alteraciones. No se observan linfonodos hiliares o mediastínicos aumentados de tamaño. Pequeña hernia hiatal Esqueleto torácico sin lesiones destructivas ni infiltrativas.

Impresión diagnóstica:
Pequeños nódulos pulmonares de aspecto benigno, sin cambios al comparar con estudio anterior.